Hallazgos:
Se obtuvo buena representación del tronco y las ramas de la arteria pulmonar. No se observan defectos de llenado sugerentes de trombos. Calibre del tronco de la arteria pulmonar dentro de rango normal, alcanza 2,8 cm. La relación entre el diámetro del ventrículo derecho y el ventrículo izquierdo es menor a 1. No se observa derrame pericárdico ni derrame pleural. A nivel del parénquima pulmonar no observo focos de condensación. Aorta de calibre conservado con algunas placas de ateroma en su pared. No se observa linfonodos mediastínicos mayores de 10 mm.

Impresión:
Examen negativo para TEP. Leve ateromatosis aórtica.